TC de tórax

Hallazgos:
Vía área principal permeable. Ascenso del hemidiafragma derecho con gran parte del hígado en el tórax, lo que condiciona atelectasia parcial del lóbulo medio y lóbulo inferior y compresión de las venas cavas y la aurícula derecha, las que se encuentran permeables. No se observa focos de condensación. No se observa derrame pleural ni neumotórax. Aorta torácica y tronco de la arteria pulmonar de calibre normal. Corazón de tamaño conservado. Leve cantidad de líquido pericárdico. Calcificaciones en arterias coronarias. Linfonodos mediastínicos de tamaño normal. Hernia hiatal por deslizamiento con parte del fondo gástrico en el tórax. Tiroides aumentada de tamaño, con algunos nódulos hipodensos parcialmente calcificados en el lóbulo derecho.

Impresión:
Ascenso del hemidiafragma derecho asociado a atelectasia parcial del lóbulo medio y lóbulo inferior, compresión de venas cavas superior e inferior y de aurícula derecha. Hernia hiatal por deslizamiento con fondo gástrico en el tórax. Bocio nodular.